TOMOGRAFÍA COMPUTADA DE TÓRAX

DESCRIPCIÓN DE HALLAZGOS:
Vía aérea principal permeable. No se observa focos de condensación. Moderado enfisema pulmonar bulboso, de predominio superior, las bulas apicales alcanza unos 9 cm a izquierda. Nódulo pulmonar sólido en el segmento basal anterior del lóbulo inferior derecho de 6 mm (imagen 249), otro pequeño nódulo lingular de 5 mm (imagen 208) y un nódulo subpleural de 3 mm en el segmento basal lateral del lóbulo inferior izquierdo (imagen 284), todos sin variaciones. No han aparecido otros nódulos. No se observa derrame pleural. Superficie pleural lisa. Grandes vasos mediastínicos permeables y de calibre conservado. Corazón de tamaño normal, sin derrame. No se identifica adenopatías. Persiste la masa de partes blandas de baja densidad con calcificaciones gruesas en el lumen del esófago medio, asociada a leve dilatación proximal, con contenido líquido, sin variaciones significativas. No se observa lesiones óseas de aspecto agresivo.

IMPRESIÓN:
Pequeños nódulos pulmonares bilaterales de naturaleza indeterminada, sin cambios. Moderado enfisema pulmonar bulboso. Masa esofágica media, sin variaciones.